Descripción de hallazgos:
Traquea y bronquios principales permeables y de calibre normal. Los pequeños nódulos pulmonares ubicados en el lóbulo medio, segmento anterior del lóbulo inferior derecho y língula no presentan cambios de morfología ni tamaño al comparar con estudios previos. No han aparecido otros nódulos. No se observan focos de condensación. Grandes vasos de configuración y calibre conservado. Corazón de tamaño normal. No se observan linfonodos hiliares o mediastínicos aumentados de tamaño. Glándulas suprarrenales normales.

Impresión:
Ca testicular operado. Nódulos pulmonares sin cambios al comparar con estudios previos.